Informe de TC de tórax
Descripción de hallazgos: Árbol traqueobronquial principal permeable. Pequeña impactación mucosa en bronquiolo subsegmentario para el segmento apicoposterior izquierdo. No se observan focos de condensación ni nódulos sospechosos. Nódulos sólidos de 2 mm en el segmento basal lateral del lóbulo inferior derecho (imagen 185) y otro dos en el segmento posterior de lóbulo superior derecho (imágenes 62 y 72). Otro nódulo subpleural de 4 mm en segmento posterior del lóbulo superior derecho, con en las características de un linfonodo (imagen 107). Engrosamiento septal liso de ambos campos pulmonares, asociado a pequeños focos en vidrio esmerilado en el segmento anterior del lóbulo superior derecho, segmento medial del lóbulo medio y basal posterior del lóbulo inferior izquierdo. No se observa engrosamiento del intersticio axial. Superficies pleurales y pericardio sin alteraciones, sin derrame. Corazón de configuración y tamaño conservado. Grandes vasos mediastínicos de trayecto y calibre normal. Pequeñas placas de ateroma cálcicas en el arco aórtico y emergencia de la arteria subclavia izquierda. No se observa linfonodos mediastínicos mayores de 10 mm. No se observa lesiones óseas traumáticas ni destructivas. Espondilosis dorsal baja. Lesiones focales de aspecto quístico de ambos lóbulos hepáticos la mayor de 33 mm. Destaca dilatación de la vía biliar intra y extra hepática, mide 13 mm a nivel del hepático común.
Impresión diagnóstica: Engrosamiento septal pulmonar bilateral y pequeños focos de vidrio esmerilado, que pueden estar en contexto de neumonía viral. Parece menos probable congestión. Dilatación de la vía biliar extrahepática, que se sugiere estudiar dirigidamente. Lesiones focales hepáticas de aspecto quístico. Ateromatosis aórtica.